Informe de TC de tórax
Descripción de hallazgos: Arbol tráqueo bronquial permeable. No hay focos de condensación ni nódulos sospechosos. Superficies pleurales y pericárdicas sin alteraciones. No hay derrame pleural. Grandes vasos mediastínicos de trayecto y calibre normal. La arteria aorta ascendente mide 31 mm., la arteria aorta descendente 26 mm. y el tronco arteria pulmonar 26 mm. No se observan placas de calcio en la pared aórtica. Algunas calcificaciones en las arterias coronarias. No se observan linfonodos mediastínicos aumentados de tamaño. Esqueleto óseo sin lesiones.
Impresión: Ateromatosis de arterias coronarias.